Hallazgos:
Árbol traqueo-bronquial principal permeable. Banda atelectásica en el segmento lingular. Pulmones sin imágenes de condensación. Nódulo sólido de 4 mm en el segmento basal posterior del LID (imagen 243). Nódulo de 3 mm en el lóbulo superior derecho (Imagen 125) Superficies pleurales y pericardio sin alteraciones. Corazón de tamaño normal. Ateromatosis calcificada aortica. Grandes vasos mediastínicos de trayecto y calibre normales. No se observan linfonodos mediastínicos aumentados de tamaño. Esqueleto torácico sin lesiones traumáticas ni infiltrativas evidentes. Pequeños nódulos tiroideos.

Impresión diagnóstica:
Pequeños nódulos pulmonares derechos inespecíficos. Ateromatosis calcificada aórtica.